Tomografía computada de tórax

Hallazgos:
Se obtuvo buena representación de la aorta torácica mediante la inyección de contraste endovenoso. La aorta torácica es de calibre normal, no hay signos de disección, hematoma intramural ni ulcera penetrante en el presente estudio. Moderada ateromatosis del arco de la aorta descendente con placas mixtas, de superficie lisa, pero en particular la imagen de úlcera penetrante descrita en estudio previo ya no es visible. Corazón moderadamente aumentado de tamaño. Múltiples calcificaciones en arterias coronarias. No observo derrame pleural ni pericárdico. En el parénquima pulmonar hay algunas bandas atelectásicas subsegmentarias pequeñas en la língula, no observo áreas de condensación. Nódulo parcialmente calcificado en el segmento posterior del lóbulo superior derecho. No observo adenopatías mediastínicas.

Impresión:
Leve a moderada ateromatosis en la aorta torácica, sin signos actuales de complicación. Cardiomegalia.